TC de tórax

Hallazgos:
Tráquea y bronquios de calibre normal, permeables. No se observan imágenes de condensación ni nódulos pulmonares sospechosos. Superficies pleurales sin alteraciones. Corazón de tamaño normal. Pericardio fino, sin derrame. Arteria pulmonar de calibre conservado. Aorta torácica de calibre en normal, con placas de ateroma parcialmente calcificadas en el cayado y en porción descendente. Troncos vasculares supraaórticos elongados, permeables. No se identifican adenopatías en mediastino. Pequeño linfonodo paracardíaco derecho de 5 mm. Cambios degenerativos de la columna dorsal. No se observan lesiones óseas destructivas evidentes. Nódulo tiroideo izquierdo hipodenso de 6 mm.

Impresión:
Examen sin evidencias de diseminación al tórax. Ateromatosis aórtica. Nódulo tiroideo izquierdo.